Informe de TC de tórax
Hallazgos: Vía aérea central permeable. Engrosamiento difuso de las paredes bronquiales e impactaciones mucosas de la vía aérea periférica, especialmente en las bases. Focos de condensación y atelectasia que comprometen la periferia de los lóbulos inferiores, lóbulo medio y língula, asociados a micronódulos centrolobulillares, algunos con disposición en "árbol en brote". Leve enfisema pulmonar paraseptal bilateral, con escasas opacidades en vidrio esmerilado subpleurales asociadas. Tenue patrón de atenuación en mosaico pulmonar bilateral, con algunas áreas de menor calibre de vasos especialmente en el lóbulo medio. No se observa derrame pleural. Grandes vasos mediastínicos de calibre conservado. Extensas calcificaciones parietales aórticas y en troncos supraaórticos. Corazón de tamaño normal, calcificación del anillo mitral y el plano valvular aórtico. No se observa derrame pericárdico. Hernia hiatal, con fondo gástrico ascendido al tórax. Linfonodos mediastínicos de hasta 10 mm. Sin lesiones óseas de carácter destructivo. Posibles secuelas traumáticas en arcos costales anteriores izquierdos.
Impresión: Focos de condensación y nódulos centrolobulillares bilaterales de predominio basal, que pueden ser de origen inflamatorio - infeccioso. Enfisema pulmonar Ateromatosis coronaria. Hernia hiatal.